Descripción de hallazgos:
Tráquea y árbol bronquial principal permeable. Pequeños divertículos traqueales a nivel de la carina. No se observa focos de condensación ni nódulos pulmonares. Pleura sin alteraciones. Corazón con degeneración caseosa del anillo de la válvula mitral. Pericardio sin alteraciones. Calcificaciones en arterias coronarias. Aumento de grosor de las paredes del VI. Grandes vasos mediastínicos de calibre normal. El tronco de la arteria pulmonar mide 23 mm. La aorta presenta ateromatosis calcificada a nivel del arco y de su porción descendente. No se observan linfonodos mediastínicos mayores de 10 mm. Adenopatías axilares derechas. No se visualiza lesiones óseas de aspecto agresivo. Masa sólida mamaria derecha, de aproximadamente 54 x 46 mm en plano axial, se extiende al plano cutáneo y compromete el aspecto lateral del músculo pectoral mayor.

Impresión:
Masa de aspecto neoplásico en la mama derecha, según lo descrito, asociada a adenopatías axilares ipsilaterales. Esclerosis de la válvula mitral. Ateromatosis aórtica y coronaria. Hipertrofia ventricular izquierda.